TC de tórax
Descripción de hallazgos: Árbol traqueo-bronquial principal permeable. Parénquima pulmonar sin imágenes de condensación. Enfisema leve paraseptal en ambos ápices pulmonares, asociado a tenues opacidades en vidrio esmerilado sugerentes de bronquiolitis respiratoria. Bandas atelectasiacas subsegmentarias bibasales de aspecto cicatricial. Nódulos calcificados de hasta 4 mm en los segmentos basal lateral del LII, apical de LSI y medial del lóbulo medio, benignos. No se observan linfonodos mediastínicos aumentados de tamaño. Corazón de tamaño normal. Pericardio sin alteraciones. Grandes vasos mediastínicos de trayecto y calibre normales. Ateromatosis calcificada de aorta y sus ramas coronarias. Lesion nodular extrapulmonar de 11 mm de diámetro transverso, con calcificación central, ubicada a nivel del arco posterior de la 7ª costilla izquierda, sin compromiso de las estructuras adyacentes, de aspecto no agresivo, probablemente osteocondroma costal. No se observa derrame pleural.
Impresión: Examen sin evidencias de diseminación torácica del primario conocido. Enfisema pulmonar leve. Bandas atelectasicas cicatriciales bibasales. Ateromatosis aortocoronaria.